Informe de TC de tórax

Descripción de hallazgos:
Arbol tráqueo bronquial principal permeable con escasas secreciones en tercio distal de la tráquea. Arquitectura pulmonar conservada. No se observa imágenes de condensación ni nódulos sospechosos. Superficie pleural y pericardio sin alteraciones. Corazón de tamaño normal. Placas calcificadas coronarias. Grandes vasos mediastínicos y supra-aórticos de calibre y trayecto conservado. No se observa linfonodos mediastínicos aumentados de tamaño ni derrame pleural. Esqueleto torácico sin lesiones destructivas.

Impresión diagnóstica:
Ateromatosis cálcica coronaria.